Tomografía computada de tórax
Hallazgos: Árbol tráqueo-bronquial principal permeable. Grandes vasos mediastínicos de trayecto y calibre normal. Nodulo periferico de 5 mm de diámetro en el segmento basal posterior del lobulo inferior izquierdo, sin variación de tamaño (se compara con tomografía computada de abdomen de abril 2010). Nodulo de 2 mm en el segmento basal lateral del lobulo inferior izquierdo. Nodulo de 3 mm en el segmento superior del lobulo inferior izquierdo. Fina banda atelectásica en el lobulo medio. No se observa derrame pleural. No se observa linfonodos mediastínicos aumentados de tamaño. Corazón de tamaño normal.
Impresión diagnóstica: Pequeños nódulos pulmonares de naturaleza indeterminada.